Antecedentes: Sarcoma de extremidad inferior diseminado. Metástasis pulmonares y adenopatías regionales. No se cuenta con exámenes previos para comparar.
Descripción de hallazgos: Vía aérea principal permeable. Se observan múltiples nódulos sólidos pulmonares bilaterales de contornos bien definidos y homogéneos, compatibles con metástasis. A derecha el de mayor tamaño en el lóbulo superior mide 18 mm (imagen 119 ). En la base del hemitórax derecho, adyacente a la superficie diafragmática, se observa una masa de 55 mm (imagen 226 en ventana mediastínica) . En el lado izquierdo el nódulo de mayor tamaño en la língula de 19 mm. (Imagen 185). Superficies pleurales y pericardio sin alteraciones. Corazón de tamaño normal. Grandes vasos mediastínicos de calibre y trayecto normal, permeables. La arteria pulmonar posee un diámetro de 28 mm. No se observan linfonodos mediastínicos aumentados de tamaño. Ateromatosis calcificada aorto-coronaria. No se observan lesiones óseas destructivas ni infiltrativas.
Impresión: Nódulos pulmonares bilaterales y masa pulmonar basal derecha compatibles con metástasis. Ateromatosis aorto-coronaria.